TC de tórax

Hallazgos:
Árbol traqueo-bronquial principal permeable. Pulmones hipo insuflados, se observan focos de condensación atelectásica en ambos lóbulos inferiores. Leve derrame pleural bilateral mayor a izquierda. Corazón de tamaño normal. Pericardio sin alteraciones. Grandes vasos mediastínicos de trayecto y calibre normales. No se observan linfonodos mediastínicos aumentados de tamaño. Esófago con sonda enteral cuyo extremo distal se encuentra en cuerpo gástrico.

Impresión:
Focos de atelectasias basales bilaterales asociado a leve derrame pleural.